HALLAZGOS: Vía aérea central permeable. No se observan focos de condensación ni nódulos sospechosos. Pequeño nódulo calcificado de 2 mm en el segmento inferior de la língula, benigno. Nódulo pulmonar de 5 mm en el segmento lingular (imagen 78),. No se observa derrame pleural ni pericárdico. Corazón de tamaño normal. Calcificaciones de las arterias coronarias. Grandes vasos mediastínicos de trayecto y calibre normales. Pequeña calcificación parietal en la unión sinotubular y en el arco aórtico, no se observa placas calcificadas en la aorta ascendente. La distancia mínima entre el plano interno del esternón y el pericardio es de 10 mm. No se observa adenopatías mediastínicas, hiliares ni axilares. Tampoco se identifica lesiones óseas traumáticas ni infiltrativas. Espondilosis dorsal. Densidad disminuida del parénquima hepático de forma global. Contenido hiperdenso de la porción declive de la vesícula biliar.
IMPRESIÓN: Ateromatosis aortocoronaria. Esteatosis hepática difusa. Contenido hiperdenso vesicular, que puede reflejar barro biliar y/o microlitiasis. Se sugiere complementar con ecotomografía.